TC de tórax
Hallazgos: Vía aérea principal permeable, con algunas zonas de engrosamiento de las paredes bronquiales en lóbulo superior derecho y lóbulos inferiores. No se observa focos de condensación ni nódulos pulmonares sospechosos. Pequeños nódulos pulmonares bilaterales de hasta 4 mm, varios calcificados. No se observa derrame pleural. Grandes vasos del mediastino de calibre conservado. Corazón de tamaño normal. No se observa adenopatías mediastínicas ni hiliares. En la región retrocrural izquierda, en estrecho contacto con la cúpula diafragmática, el arco costal y el cuerpo vertebral adyacentes se observa una imagen nodular ovalada con densidad de partes blandas bien delimitada, que mide aproximadamente 34 x 14 mm, con una calcificación puntiforme excéntrica, sin alteraciones del tejido que la circunda. Esqueleto torácico sin lesiones destructivas.
Impresión: Masa de partes blandas retrocrural izquierda de naturaleza indeterminada, de aspecto no agresivo, que puede corresponder a una lesión de origen neural. Puede ser de utilidad complementar estudio con RM de columna.